INFORME DE TC DE TÓRAX

HALLAZGOS:
Esofagectomía laparoscópica más ascenso gástrico tubulizado, sospecha de sepsis foco pulmonar. Hallazgos. Vía aérea principal permeable. Moderado derrame pleural derecho, con densidad líquida y contornos convexos en el lóbulo superior, además de componente intracisural. Leve derrame pleural izquierdo. Opacidades en vidrio esmerilado peribroncovasculares mal definidas en el lóbulo superior izquierdo y, en menor medida, el segmento basal anteromedial del lóbulo inferior izquierdo. No se observa neumotórax. Grandes vasos mediastínicos permeables y de calibre conservado. Catéter yugular derecho con extremo distal en vena cava superior. Corazón de tamaño normal, no se observa derrame pericárdico. Trayecto de esofagostomía cervical lateral izquierdo. Estómago tunelizado en el mediastino a derecha, con trayecto de sonda con extremo distal infradiafragmático. No se observa colecciones mediastínicas, sólo líquido laminar rodeando el estómago. Algunos linfonodos mediastínicos de hasta 6 mm a nivel paracardíaco derecho. Aisladas burbujas de gas en relación a trayecto de tubo antiguo en la pared torácica a derecha. Sin lesiones óseas de carácter agresivo.

IMPRESIÓN:
Moderado derrame pleural derecho con algunos signos de loculación. Leve derrame pleural izquierdo. Focos de vidrio esmerilado en el pulmón izquierdo, de aspecto inflamatorio.